Tomografía computada de tórax

Descripción de hallazgos:
Artefacto de movimiento cardiaco, que limita la evaluación del examen. Se logró buena opacificación de la arteria pulmonar y sus ramas. Defecto de llene en rama lobar para el LSD, ramas segmentarias para el LM y LID, y ramas segmentarias para el LSI, lingula y LII, de aspecto agudo. Tronco de la arteria pulmonar de 28 mm de diámetro, normal. Aumento de tamaño del ventrículo derecho, con abombamiento septal y relación VD/VI > 1. Aorta de calibre normal, con placas parietales calcificadas. No se observa adenopatías mediastínicas ni hiliares. Superficies pleurales y pericardio sin alteraciones. Árbol traqueo-bronquial principal permeable. Atelectasias subsegmentarias bibasales y en língula. No se observa imágenes de condensación ni nódulos sospechosos. Esqueleto torácico sin lesiones traumáticas ni infiltrativas evidentes.

Impresión:
Tromboembolismo pulmonar bilateral, con signos de sobrecarga ventricular derecha. Ateromatosis cálcica aortica.